Informe de TC de tórax
Hallazgos: Examen técnicamente adecuado, con buena opacificación de la arteria pulmonar y sus ramas. Se identifican múltiples defectos de llene centrales, que comprometen a derecha las ramas lobares para los lóbulos superior e inferior, y ramas segmentarias para los segmentos anterior y posterior del LSD, lateral del LM y basales del LID. A izquierda, comprometen la rama lobar para el lóbulo inferior y ramas segmentarias basales y de la língula. Tronco de la arteria pulmonar de 24 mm de diámetro. Cámaras cardiacas de tamaño conservado, con relación VD/VI < 1. Grandes vasos mediastínicos sin alteraciones. Adenopatía subcarinal de 11 mm. Superficies pleurales y pericardio sin alteraciones. Árbol traqueo-bronquial principal permeable. En la periferia del segmento lateral del lóbulo medio, se identifica una opacidad heterogénea de base pleural y morfología en cuña, sugerente de infarto. Esqueleto torácico sin lesiones traumáticas ni infiltrativas evidentes. A nivel infradiafragmático, se identifica una gran masa de aspecto neoplásico de 10 x 70 x 100 mm que muestra realce heterogéneo, y que reemplaza gran parte del parénquima renal, extendiéndose hacia el espacio perirrenal y pararrenal posterior, con pérdida focal del plano de clivaje con las estructuras musculares paravertebrales. Existe además compromiso tumoral de la vena renal derecha y que se insinúa en la vena cava a este nivel. La vena cava infrarrenal muestra un defecto de llene que se extiende a ambas venas iliacas comunes y externas, y a la vena femoral común izquierda. Quistes hepáticos (2) de hasta 17 mm. No se identifican lesiones óseas traumáticas ni destructivas en el esqueleto axial.
Impresión diagnóstica: Tromboembolismo pulmonar de aspecto agudo lobar a derecha y segmentario a izquierda, sin signos de sobrecarga ventricular. Infarto pulmonar en el lóbulo medio. Masa de aspecto neoplásico renal derecha, con característica de carcinoma de células renales, con trombo tumoral de la vena renal y que se insinúa vena cava inferior. Trombosis de aspecto agudo que compromete la vena cava inferior, iliacas comunes y externas en forma bilateral y femoral común izquierda.